Tomografía computada de tórax

Hallazgos:
Sospecha de cáncer de colon. Hallazgos. Vía aérea principal permeable, con secreciones en el lumen de la tráquea. Tapones mucosos en la vía aérea distal. No se observa focos de condensación Varios nódulos pulmonares sólidos bilaterales (en número mayor a 10) de centro hipodenso, de predominio basal, de distintos tamaños, con distribución aleatoria, el mayor peribroncovascular en el lóbulo inferior derecho de 8 mm (imagen 171). Ascenso de la cúpula frénica derecha. No se observa derrame pleural. Grandes vasos mediastínicos permeables y de calibre conservado. Leve dilatación del sistema venoso ácigos - hemiácigos. Corazón de tamaño normal, no se observa derrame pericárdico. Linfonodos de 9 mm paracardíacos derechos y paraesofágico inferior izquierdo de 6 mm. Sin lesiones óseas de carácter agresivo. No se visualiza la glándula tiroides.

Impresión diagnóstica:
Nódulos pulmonares bilaterales que pueden corresponder a implantes secundarios. Adenopatías paracardíacas derechas.